TC de tórax

Descripción de hallazgos:
Árbol tráqueo-bronquial principal permeable. Grandes vasos mediastínicos de trayecto y calibre normal. Signos de enfermedad pulmonar difusa caracterizada por densidades reticulares intralobulillares de distribución periférica y de predominio basales, asociadas a bronquiolectasias por tracción lo que indica fibrosis. No se observa panal. Pequeño nodulo solido de 5 mm en el segmento posterior del lóbulo superior derecho. No se observa derrame pleural. No se observa linfonodos mediastínicos aumentados de tamaño. Corazón de tamaño normal. Campos post quirúrgicos en vertebra dorsal D5 y D6 (resección elementos posteriores). Colelitiasis.

Impresión diagnóstica:
Enfermedad pulmonar difusa con elementos de fibrosis, con patrón posible UIP (o NSIP fibrosa).